Descripción de hallazgos:
Árbol tráqueo-bronquial principal permeable. Bronquio traqueal derecho, con ramas bronquiales para el lóbulo superior. Pulmones adecuadamente insuflados, sin imágenes de condensación ni nódulos sospechosos. Dos pequeños nódulos de 3 mm en los segmentos anterior de lóbulo superior derecho (imagen 59) y medial del lóbulo medio (imagen 68). Lóbulo pulmonar de la vena ácigos, como variante anatómica. Superficies pleurales y pericardio sin alteraciones. Grandes vasos mediastínicos de trayecto y calibre normal. Placas ateromatosas en arco aórtico y aorta descendente. Corazón de tamaño normal. Calcificaciones en arterias coronarias. Linfonodo paratraqueal inferior derecho de 10 mm en el eje menor y linfonodos hiliares bilaterales de hasta 8 mm. Pequeño nódulo hipodenso tiroideo izquierdo de 3 mm. Esqueleto torácico sin lesiones traumáticas ni infiltrativas evidentes.

Impresión diagnóstica:
Pequeños nódulos pulmonares derechos de naturaleza indeterminada. Linfonodos mediastínico derecho e hiliares bilaterales levemente aumentados de tamaño. Ateromatosis aórtica y coronaria.